TC de tórax
Descripción de hallazgos: Tráquea y bronquios permeables. Secreciones en la tráquea. Enfermedad pulmonar intersticial con algunos elementos de fibrosis superior. Ha aumentado levemente el vidrio esmerilado y retículo basal al comparar con estudio previo del año 2014. No se observan focos de condensación o nódulos sospechosos. No se observa derrame pleural. Arteria pulmonar de calibre conservado. Aorta torácica dilatada en la porción ascendente, mide 46 mm, sin cambios significativos. El cayado aórtico mide 29 mm y la aorta descendente proximal 31 mm. Aterosclerosis aórtica y de arterias coronarias. Corazón con aumento de tamaño de las cavidades derechas. Adenopatías hiliares izquierdas confluentes que siguen las estructuras broncovasculares especialmente las del lóbulo inferior con disminución de calibre de la arteria para este lóbulo, sin evidentes signos de infiltración. Linfonodos mediastínicos e hiliares derechos de tamaño normal. No se observan adenopatías cervicales inferiores y/o axilares. Estructura ósea sin lesiones destructivas o infiltrativas.
Impresión diagnóstica: Adenopatías hiliares izquierdas de aspecto neoplásico. Se sugiere considerar estudio histológico. Signos enfermedad pulmonar intersticial con elementos de fibrosis que muestra leve aumento del retículo y el vidrio esmerilado basal al comparar con estudio previo. Dilatación de cavidades cardíacas derechas. Dilatación de aorta ascendente.